Informe de TC de tórax
Antecedentes clínicos: Obs. síndrome paraneoplásico. Se dispone de angiotomografía computada previa del 30 de enero del 2019.
Hallazgos: Tráquea y bronquios de calibre normal, permeables. Algunas secreciones traqueobronquiales. No se han agregado lesiones nodulares pulmonares ni áreas de condensación. No hay evidencias de derrame pleural. Corazón de tamaño normal. Cambios postquirúrgicos de cirugía de revascularización miocárdica con LIMA permeable y múltiples calcificaciones en coronaria nativa. Puente arterial impresiona permeable en este estudio no dirigido. Arteria pulmonar de calibre normal. Ateromatosis aórtica y de tronco vasculares supraaórticos, no obstructiva, sin cambios. No se han agregado adenopatías en mediastino. Linfonodos calcificados. No se identifica lesiones óseas destructivas. Cerclajes esternales sin cambios. Fracturas en consolidación, con callo óseo en arco anterior del 6ª arco costal derecho e izquierdo.
Impresión: Ateromatosis aórtica y de tronco vasculares supraaórticos no obstructiva, sin cambios. Cambios postquirúrgicos de cirugía revascularización miocárdica. Fracturas en consolidación de arcos costales bilaterales. Resto sin variación.